Tomografía computada de tórax
Hallazgos: No se logra opacificación adecuada de la arteria pulmonar, presenta 81 UH, en estas condiciones no se identifican defectos de llenado sugerentes de trombos. Arteria pulmonar de calibre normal, mide hasta 25 mm de diámetro máximo. La relación ventrículo derecho - ventrículo izquierdo es menor a 1 y no se observa desviación del tabique interventricular hacia la izquierda. Árbol tráqueo-bronquial principal permeable. Grandes vasos mediastínicos de trayecto y calibre normal. Pulmones bien insuflados, sin imágenes de condensación. Pequeñas bandas atelectásicas subsegmentarias bilaterales No se observa derrame pleural. No se observa linfonodos mediastínicos aumentados de tamaño. Corazón de tamaño normal.
Impresión: Pequeñas bandas atelectásicas subsegmentarias bilaterales.